Informe de TC de tórax

Descripción de hallazgos:
Tráquea y bronquios permeables, de calibre conservado. No se observan focos de condensación ni nódulos sospechosos. Bandas atelectásicas basales bilaterales. Leve engrosamiento septal basal derecho. Leve derrame pleural izquierdo con densidad rango líquido, sin signos de tabicación. Derrame pleural marginal derecho. Aorta torácica y arteria pulmonar de calibre conservado. Aterosclerosis aórtica y coronaria. Corazón de tamaño normal. No se observan adenopatías hiliares o mediastínicas. Estructura ósea sin lesiones infiltrativas o destructivas.

Impresión:
Leve derrame pleural bilateral. Atelectasias basales bilaterales.